TC de tórax

Descripción de hallazgos:
Artefacto de movimiento respiratorio, que degrada la calidad del estudio. Vía aérea principal permeable. No se observa focos de condensación ni nódulos pulmonares mayores de 4 mm. No se observa derrame pleural. Grandes vasos mediastínicos de trayecto y calibre conservados. Corazón de tamaño normal. Tejido tímico en mediastino anterior. Linfonodos mediastínicos normales. Esqueleto torácico sin lesiones destructivas.

Impresión:
Examen sin evidencias de diseminación secundaria.